TC de tórax

Descripción de hallazgos:
Vía aérea principal permeable. No hay focos de condensación. El nódulo de 2 mm del segmento lateral del lóbulo medio no presenta cambios significativos. No se observa nuevos nódulos pulmonares mayores 4 mm. Opacidades lineales bibasales probablemente atelectásicas. Moderado derrame pleural bilateral. Corazón aumentado de tamaño a expensas de cavidades derechas. Leve derrame pericárdico. Grandes vasos del mediastino permeables, dilatación aneurismática de la aorta ascendente de hasta 46 mm. Como variante anatómica se observa arteria subclavia derecha aberrante. Falta de representación del tronco venoso izquierdo, que probablemente representa secuela de trombosis antigua, asociada a presencia de colaterales venosas paravertebrales y la pared torácica izquierda. Reservorio subcutáneo pared torácica superior derecha con extremo de catéter en tronco venoso derecho. No se observa adenopatías mediastínicas. Osificación del ligamento longitudinal anterior en un trayecto largo de la columna torácica media y baja. Cambios degenerativos manubrio-esternales. No se observan lesiones osteolíticas en el esqueleto torácico.

Impresión:
Pequeño nódulo pulmonar derecho, estable. No se observan nuevos nódulos pulmonares. Moderado derrame pleural bilateral. Leve derrame pericárdico. Dilatación aneurismática de la aorta ascendente. Secuela de trombosis de tronco venoso izquierdo. Hiperostosis idiopática esquelética difusa.